INFORME DE TC DE TÓRAX

HALLAZGOS:
Tráquea y bronquios principales permeables. Consolidación pulmonar de bordes irregulares y marginado parcialmente por vidrio esmerilado en lóbulo inferior izquierdo que ha aumentado respecto a estudio previo, en control actual muestra mayor extensión en los segmentos superior y basales del lóbulo inferior izquierdo, extendiéndose a la língula. También han aparecido pequeños focos de condensación en el lóbulo inferior derecho. Oblitera bronquios subsegmentarios y determina retracción cisural. Ya no se identifica el área quística en el espesor de la consolidación. sugerente de cavitación. Existen algunos pequeños nódulos satélites. También persisten las opacidades nodulares en los distintos segmentos pulmonares bilaterales, algunos de los cuales han aumentado de tamaño, por ejemplo el nódulo paracisural del lóbulo superior derecho (imagen 185) actualmente mide 9 mm (antes 4 mm). Leve derrame pleural izquierdo, de similar cuantía. No se observa derrame pleural a derecha. Corazón de tamaño normal. Imagen de densidad metálica adyacente al VD de 3 mm, sin cambios. Arteria pulmonar y aorta de calibres normales. Adenopatías paratraqueal derecha, subaórticas, paraaórticas y en hilio pulmonar izquierdo de 10 mm y subcarinal de 17 mm, sin cambios. Algunas calcificaciones aparentemente en trayectos vasculares del lóbulo inferior derecho. No se identifican lesiones óseas destructivas.

IMPRESIÓN:
Progresión en tamaño y extensión del foco de consolidación del lóbulo inferior izquierdo, actualmente compromete también la língula y se han agregado focos de condensación en el lóbulo inferior derecho. Múltiples nódulos pulmonares bilaterales posiblemente inflamatorios, algunos han aumentado de tamaño. Adenopatías hiliares y mediastínicas, sin cambios. Persiste el leve derrame pleural izquierdo.